Tomografía computada de tórax
Hallazgos: Árbol traqueo-bronquial principal permeables. El ápice pulmonar izquierdo se observan algunas bandas parenquimatosas densas, asociadas a disminución de volumen, bronquiectasias y bronquiolectasias por tracción. Pequeños nódulos calcificados en lóbulos superiores, benignos. Patrón de atenuación en mosaico bilateral, de distribución en parche bilateral, que en algunas zonas se acentúa en la adquisición espirativa, compatible con áreas de atrapamiento aéreo. Superficies pleural y pericárdica sin alteraciones. No se observan linfonodos mediastínicos aumentados de tamaño, hay algunos parcialmente calcificados. Corazón de tamaño normal. Grandes vasos mediastínicos de trayecto y calibre normal. Ateromatosis calcificada de aorta, troncos supraaórticos y coronarias. Leves cambios degenerativos de la columna dorsal.
Impresión: Signos de bronquiolitis constrictiva. Cambios cicatriciales apicales izquierdos. Ateromatosis aortocoronaria y de troncos supraaórticos.